HALLAZGOS:
Tráquea y bronquios principales permeables. Retículo intralobulillar periférico asociado a opacidades en vidrio esmerilado, bronquiolectasias, con mayor compromiso del segmento posterior del lóbulo superior derecho y de los segmentos superiores de ambos lóbulos inferiores. Hacia las bases se observa distribución predominantemente peribroncovascular del retículo y vidrio esmerilado, así como también algunas bronquiectasias y bronquiolectasias por tracción Áreas de respeto subpleural hacia las bases. No observa panalización. Respecto estudio al previo han disminuido de forma significativa las imágenes de consolidación pulmonar y relleno alveolar. Corazón de tamaño conservado. pericardio fino, sin derrame. Calcificaciones en vasos coronarios y en el plano valvular aórtico Aorta torácica de calibre conservado, con diámetro máximo de 26 mm en aorta ascendente, elongada, con placas ateromatosas mixtas. Troncos supraaórticos elongados, también muestran algunas placas ateromatosas mixtas. Tronco de la pulmonar o calibre normal, mide 27 mm. No se observa derrame pleural. Calcificación pleural izquierda, de aspecto secuelar. No identifico adenopatías mediastínicas. Pequeña hernia hiatal por deslizamiento: Espondilosis y desviación escoliótica de la columna torácica.

IMPRESIÓN:
Se han resuelto los extensos focos de consolidación y de relleno alveolar, persistiendo densidades reticulares y en vidrio esmerilado, asociado a bronquiolectasias y bronquiectasias según lo descrito. Si bien pudieran estos hallazgos estar en contexto de una enfermedad pulmonar intersticial difusa, también pueden corresponder a la etapa de resolución de un extenso compromiso inflamatorio infeccioso. Se sugiere controlar para adecuada caracterización. Ateromatosis aórtica y coronaria y de vasos supraaórticos. Hernia hiatal.